TC DE TÓRAX
HALLAZGOS: Acentuado artefacto de movimiento respiratorio, que disminuye la calidad de imagen. Vía aérea principal permeable. No se observa nódulos pulmonares, tampoco derrame pleural. Grandes vasos mediastínicos permeables y de calibre normal. Corazón de tamaño normal. Leve derrame pericárdico. Linfonodos mediastínicos de hasta 10 mm paratraqueal inferior. Sin lesiones óseas de carácter agresivo.
IMPRESIÓN DIAGNÓSTICA: Sin evidencias de diseminación secundaria. Leve derrame pericárdico.